TC DE TÓRAX

DESCRIPCIÓN DE HALLAZGOS:
Vía aérea principal permeable. Patrón micronodular difuso bilateral de distribución aleatoria que compromete todos los lóbulos pulmonares, compatible con patrón miliar. Se observan además algunos pequeños focos de relleno alveolar periféricos bilaterales. No se identifican cavitaciones. Superficies pleurales y pericardio sin alteraciones. Grandes vasos mediastínicos de trayecto y calibre normal. Pequeñas adenopatías hiliares bilaterales de hasta 10 mm. Corazón de tamaño normal. Esqueleto torácico sin lesiones traumáticas o destructivas evidentes. Menor densidad del pool vascular respecto al miocardio, lo que sugiere signos de anemia.

IMPRESIÓN:
Extenso patrón micronodular difuso bilateral y pequeños focos de relleno alveolar de aspecto inflamatorio infeccioso, a considerar TBC miliar.